TC de tórax

Hallazgos:
Arbol traqueobronquial principal permeable. Persiste leve disminución de calibre del bronquio para el lóbulo inferior izquierdo por compresión extrínseca dada por adenopatías hiliares. Ha desaparecido imagen nodular endoluminal del bronquio fuente derecho visible en exámenes previos. No se observa imágenes de condensación. Nódulos pulmonares bilaterales, que impresionan de similar tamaño que en exámenes previos. A modo de ejemplo: Segmento anterior del lóbulo superior izquierdo: 14 mm (previo 14 mm). Segmento medial del lóbulo medio: 9 mm (9 mm). Segmento basal medial del lóbulo inferior derecho: actual 15 mm (previo 14 mm). Lingular inferior: 17 mm (previo 16 mm). No se observa derrame pleural ni neumotórax. Grandes vasos mediastínicos permeables. Aorta con algunas placas de ateroma calcificadas parietales, la aorta ascendente mide 40 mm. El tronco de la arteria pulmonar mide 27 mm. Adenopatías mediastínicas e hiliares bilaterales, algunas de centro hipodenso, la adenopatía hiliar derecha mide 27 mm y la subcarinal 29 mm, sin cambios significativos. Cámaras cardiacas de tamaño normal. Areas de enfisema centrolobulillar y paraseptal bilateral.

Impresión diagnóstica:
Nódulos pulmonares bilaterales compatibles con implantes secundarios, estables respecto a exámenes previos. Ha desaparecido nódulo endobronquial derecho. Adenopatías hiliares y mediastínicas de similar tamaño que en examen previo. Leve dilatación de la aorta ascendente y ateromatosis aórtica. Enfisema pulmonar.